TOMOGRAFÍA COMPUTADA DE TÓRAX

HALLAZGOS:
Vía aérea principal permeable. Engrosamiento bronquial difuso. Se observa la presencia de bronquiectasias cilíndricas en segmentos basales de ambos lóbulos inferiores. No se observan imágenes de condensación. Nódulos pulmonares bilaterales, los de mayor tamaño de 6 mm en el segmento lateral del lóbulo medio (imagen 177), de 8 mm en el segmento basal lateral del lóbulo inferior derecho (imagen 197) y de 7 mm en el segmento basal posterior del lóbulo inferior izquierdo Finas densidades reticulares subpleurales bilaterales de predominio basal, asociado a la presencia de opacidad en vidrio esmerilado. Moderado enfisema paraseptal y centroacinar de predominio en lóbulos superiores. Pericardio sin alteraciones. No se observa derrame pleural. Grandes vasos mediastínicos de calibre y trayecto normales. Placas de ateroma hipodensas en aorta y vasos supraaórticos, algunas con pequeñas calcificaciones. Corazón de tamaño normal. Calcificaciones en vasos coronarios, con stent en CD. No se observan adenopatías mediastínicas. Esqueleto torácico sin lesiones de aspecto agresivo. Cambios degenerativos en columna dorsal. Glándula tiroides aumentada de tamaño, con algunas pequeñas calcificaciones en el lóbulo derecho.

IMPRESIÓN:
Los hallazgos descritos impresionan estar en contexto de una enfermedad intersticial difusa asociada a tabaco. Leve a moderado enfisema. Nódulos pulmonares bilaterales, de aspecto indeterminado. Bronquiectasias cilíndricas basales. Ateromatosis aortocoronaria. Bocio con algunas calcificaciones, que por ser mejor caracterizado por ultrasonido.